TC DE TÓRAX
HALLAZGOS: Árbol traqueo-bronquial principal permeable. Pulmones adecuadamente insuflados, sin imágenes de condensación. Nódulos pulmonares sólidos de hasta 3 mm en el lóbulo inferior izquierdo (imagen 166) y lóbulo inferior derecho (imágenes 201 y 202). Nódulo de 4 mm que impresiona depender de la pleura basal izquierda (imagen 291). Restantes superficies pleurales y pericardio sin alteraciones. No se observa derrame pleural. Corazón de tamaño normal. Grandes vasos mediastínicos de trayecto y calibre normales. Tenue ateromatosis de la aorta y sus ramas supra aórticas. No se observan linfonodos mediastínicos aumentados de tamaño. Esófago distendido, presenta contenido con densidad líquida hasta el nivel del arco aórtico. Esqueleto torácico sin lesiones destructivas evidentes. Nódulo del lóbulo tiroideo derecho.
IMPRESIÓN DIAGNÓSTICA: Nódulos pulmonares bilaterales y otro nódulo basal izquierdo posiblemente pleural, todos de naturaleza indeterminada. Esófago distendido con contenido líquido. Tenue ateromatosis de aorta y sus ramas principales. Nódulo del lóbulo tiroideo derecho.